TC de tórax

Hallazgos:
Árbol traqueo-bronquial principal permeable. Masa con densidad partes blandas en la región glótica, concordante con diagnóstico de referencia, descrita en tomografía computada de cuello reciente. En el segmento apical del lóbulo superior derecho se observa 2 nódulos en vidrio esmerilado de 7 mm y 4 mm respectivamente (71). Tenues densidades micronodulares en vidrio esmerilado periféricas en los lóbulos superiores, posiblemente bronquiolitis respiratoria en relación con hábito tabáquico. Trazas de enfisema centrolobulillar. Superficies pleurales y pericardio sin alteraciones. Corazón de tamaño normal. Grandes vasos mediastínicos de trayecto y calibre conservado. Escasas calcificaciones parietales de arco aórtico. No se observa adenopatías mediastínicas. Linfonodo infratiroideo a 5 mm, inespecífico. Pequeño nódulo hipodenso tiroideo derecho. Esqueleto torácico sin lesiones infiltrativas evidentes. Secuelas de fracturas costales izquierdas. Incurvación escoliótica de columna dorsolumbar de convexidad izquierda. Tejido tímico en mediastino anterior, posiblemente por hiperplasia. Lesión focal hepática hipervascular en el segmento VIII de 11 mm, otras similares pequeñas de 4 mm en los segmentos VI y III; nódulo hipodenso de 15 mm en el segmento II, de aspecto quístico.

Impresión:
Nódulos (2) en vidrio esmerilado en el lóbulo superior derecho, de naturaleza indeterminada. Se sugiere controlar en tres a seis meses. Pequeño nódulo tiroideo izquierdo. Ateromatosis aórtica. Lesiones focales hepáticas, pudieran corresponder a hemangiomas.